Tomografía computada de tórax
Hallazgos: Marcado ascenso hemidiafragma derecho. Árbol traqueo-bronquial principal permeable. Cambios postquirúrgicos pulmonares derechos, aparentemente por lobectomía inferior derecha. Bronquiectasias cilíndricas y algunas varicosas en el lóbulo medio, língula e inferiores asociado a engrosamiento de paredes bronquiales. Se han resuelto los focos de condensación bilaterales vistos en examen previo, persistiendo escasos focos de relleno alveolar y vidrio esmerilado periféricos en el segmento anterior del lóbulo superior izquierdo, língula y lóbulo inferior izquierdo. Engrosamiento septal liso bilateral leve. Patrón en mosaico difuso, con áreas de menor atenuación y menor número de estructuras vasculares, especialmente a derecha. No se observa nódulos pulmonares sospechosos. Leve engrosamiento pleural basal derecho, de aspecto residual. No se observa derrame significativo. Pericardio fino. Corazón de tamaño normal. Tronco de la arteria pulmonar mide 30 mm. Resto de vasos mediastínicos de calibre y trayecto normales. Ateromatosis cálcica aórtica. No se observa linfonodos mediastínicos aumentados de tamaño. Leve aumento de tamaño del linfonodos axilares bilaterales hasta 20 mm y cervicales inferiores izquierdos hasta 12 mm. Fusión del séptimo y octavo arcos costales posteriores derechos cambios de aspecto postquirúrgico torácicos derechos. Sin lesiones óseas infiltrativas. Quiste hidatídico calcificado en el lóbulo hepático derecho.
Impresión: Resolución casi completa de los focos de condensación descritos en examen previo. Bronquiectasias y signos de bronquiolitis constrictiva. Pequeñas adenopatías axilares bilaterales y cervicales inferiores izquierdas, inespecíficas. Ateromatosis aórtica.